Tomografía computada de tórax
Hallazgos: Tráquea y bronquio fuentes permeables. Grandes vasos mediastínicos de calibre y trayecto conservado. Pulmones bien insuflados. Se observan numerosas opacidades nodulares bilaterales y de predominio a derecha, algunos sólidos y otros en vidrio esmerilado. La mayoría centro lobulillares de hasta 10 mm. Corazón de tamaño conservado. Linfonodos paratraqueales inferiores bilaterales discretamente aumentados de tamaño. Pericardio sin alteraciones. Superficies pleurales sin alteraciones. No se observan lesiones en ventana ósea.
Impresión diagnóstica: Nódulos pulmonares bilaterales asociados a escasas adenopatías mediastínicas. El diagnóstico diferencial es amplio e incluye lesiones inflamatorias y neoplásicas.